Tomografía computada de tórax
Descripción de hallazgos: Árbol tráqueo-bronquial principal permeable. Estenosis de la traquea proximal en zona de la traqueostomía. En espiración alcanza un diámetro de 7 mm. Discreta dilatacion del tronco de la arteria pulmonar. Se observa una zona de atenuación en vidrio esmerilado en el segmento basal medial del lobulo inferior derecho y otros focos aislados en segmentos basales de este lobulo y lobulo medio. Pequeños nódulos pulmonares bilaterales, menores de 3 mm (al menos tres en el lobulo medio, cinco en el lobulo inferior derecho, dos en el lobulo inferior izquierdo, uno en la língula). Imagen sugerente de linfonodo intrapulmonar en el hilio derecho de 11 mm de diámetro, adyacente al bronquio basal común del LID. No se observa derrame pleural. No se observa linfonodos mediastínicos aumentados de tamaño. Corazón de tamaño normal.
Impresión: Pequeños nódulos pulmonares de naturaleza indeterminada. Adenopatía hiliar derecha. Focos de atenuación en vidrio esmerilado en el lobulo inferior derecho y lobulo medio posiblemente infecciosos.